Hallazgos:
Traquea y bronquios principales permeables. Bronquiectasias cilíndricas aisladas en lóbulo medio y lóbulo superior izquierdo. Nódulo pulmonar en vidrio esmerilado, que mide 7 mm, ubicado en el segmento anterior del lóbulo superior derecho (imagen 94). Bandas atelectásicas bibasales. Áreas de fibrosis paravertebral bilaterales, en relación a osteofito de vértebras dorsales. Superficies pleurales lisas, sin derrame. Grandes vasos mediastínicos de trayecto y calibre conservado. Linfonodos mediastínicos, hiliares y parietales menores a 10 mm. Corazón de tamaño normal. Pericardio sin alteraciones. No es posible evaluar cámaras cardíacas por ausencia de medio de contraste. Placas de ateroma calcificadas en el arco aórtico y arterias coronarias y válvula aórtica. Colelitiasis.

Impresión:
Nódulo pulmonar subsolido del lóbulo superior derecho, de aspecto inespecífico. Bronquiectasias cilíndricas.